TOMOGRAFÍA COMPUTADA DE TÓRAX
HALLAZGOS: Regular densidad de contraste en el territorio vascular pulmonar. En estas condiciones no se observan evidentes defectos de llene que sugieran tromboembolismo. El tronco de la arteria pulmonar es de calibre normal, mide 20 mm. Corazón de tamaño normal. La relación ventrículo derecho-ventrículo izquierdo es menor de 1. No se observan defectos sugerentes de trombos en las cámaras cardíacas. Aorta torácica de trayecto y calibre conservado. Arterio-esclerosis aórtica. Linfonodos hiliares y mediastínicos normales. El esófago se encuentra moderadamente distendido con el medio de contraste. En la región distal se observa una anastomosis con el yeyuno, sin hallazgos sugerentes de filtraciones en estudio. No se observan colecciones adyacentes o gas libre en el mediastino o en el abdomen. Leve derrame pleural bilateral. Atelectasia pasiva en los lóbulos inferiores asociado al derrame.
IMPRESIÓN: Examen sin hallazgos evidentes de tromboembolismo pulmonar o sobrecarga ventricular derecha. Leve derrame pleural bilateral y atelectasia pasiva en los lóbulos inferiores asociado al derrame.